Informe de TC de tórax

Hallazgos:
Se obtuvo una adecuada representación del tronco y las ramas de la arteria pulmonar. Hay adecuada permeabilidad visible hasta el nivel segmentario. El tronco de la arteria pulmonar está aumentado de calibre, alcanzando 3.3 cm. La relación de diámetro ventrículo derecho - ventrículo izquierdo es menor a 1, hay dilatación del ventrículo izquierdo, que alcanza un diámetro transverso de 5.8 cm. Derrame pleural bilateral severo, que alcanza un espesor de 6.3 cm a derecha y 4 cm a izquierda, no se demostró realce de las hojas pleurales. Aorta de calibre normal, hay marcada ateromatosis del arco aórtico, con placas mixtas, que también comprometen la emergencia de los troncos supraaórticos, determinando estenosis leve de arteria innominada y estenosis moderada de la subclavia izquierda. Árbol traqueo bronquial principal permeable. En el parénquima pulmonar destacan septos engrosados, con aspecto sugerente de edema pulmonar, atelectasia pasiva de ambos lóbulos inferiores en relación al derrame. Derrame pericárdico moderado, alcanzando su mayor espesor por la cara diafragmatica donde mide aproximadamente 2 cm. No se demostró adenopatías mediastínicas. En los cortes que incluyen abdomen, se observa un aumento de tamaño y perdida de la estructura, de aspecto infiltrativo del riñón izquierdo, en su mitad superior, que se extiende hacia el espacio perirrenal, además de hepato-esplenomegalia.

Impresión:
Sin evidencias de tromboembolismo pulmonar actual. Signos de hipertensión pulmonar. Derrame pleural bilateral severo. Cardiomegalia y dilatación del ventrículo izquierdo. Derrame pericárdico moderado. Ateromatosis del arco aórtico, estenosis moderada de la arteria subclavia izquierda en su origen. Masa infiltrativa del retroperitoneo, que se extiende infiltrando el riñón izquierdo, asociado a hepatoesplenomegalia, se sugiere caracterizar con tomografía computada de abdomen.